HALLAZGOS: Arteria pulmonar a nivel de su tronco principal y sus principales ramas de calibre conservado, sin defectos endoluminales. Se observa catéter venoso central con su extremo distal a nivel de vena cava superior. Corazón de tamaño normal. Árbol traqueobronquial de calibre normal. No se observan linfonodos mediastínicos aumentados de tamaño. Pulmones bien expandidos, presentan algunas finas imágenes de condensación atelectásica bibasales asociado a derrame pleural en escasa cuantía. Nodulo de 6 mm de diametro en el lobulo medio. Aorta de calibre normal. Las ramas supraaórticas de configuración habitual.
IMPRESIÓN: Examen negativo para TEP. Leve cantidad de derrame pleural bilateral. Pequeño nodulo pulmonar de naturaleza indeterminada